Tomografía computada de tórax
Hallazgos: Árbol traqueo-bronquial principal permeable. No se observa focos de condensación ni nódulos sospechosos. Opacidades nodulares de hasta 8 mm de morfología polifgonal, dos en relación a las cisuras menor derecha y mayor izquierdo (imágenes 133 y 119) y otra adosado a estructura vascular en língula, con aspecto linfonodos intrapulmonares. No identifico nódulos pulmonares sospechosos. Superficies pleurales y pericardio sin alteraciones. Corazón de tamaño normal. Grandes vasos mediastínicos de calibre y trayecto conservados. No se observan adenopatías mediastínicas. Esqueleto torácico sin lesiones destructivas. Hemangioma en cuerpo vertebral de T9. Espondilosis dorsal. Fractura costal antigua del arco posterior de la 8ª costilla izquierda.
Impresión: Estudio torácico sin hallazgos patológicos significativos. Fractura antigua de la 8ª costilla izquierda.